TC de tórax

Hallazgos:
Tráquea y bronquios permeables, con aumento del diámetro AP de la tráquea, con un diámetro mínimo transverso de 11 mm medido a nivel de la escotadura supraesternal. Leve engrosamiento las paredes bronquiales. Enfisema paraseptal y centrilobular leve. Bandas atelectásicas basales bilaterales. Sin condensaciones, nódulos sospechosos, derrame pleural ni neumotórax. No se observa linfonodos mediastínicos mayores a 10 mm. Corazón de tamaño normal. Grandes vasos mediastínicos de calibre normal. Aorta descendente de trayecto tortuoso. Ateromatosis con placas parcialmente calcificadas en aorta, arterias coronarias y vasos supraaórticos. Como variante anatómica, arteria subclavia derecha aberrante. Dilatación y defecto de llene central en rama de la arteria pulmonar para el segmento basal medial del lóbulo inferior derecho y rama subsegmentaria basal anterior del mismo lóbulo, compatible con trombo. Cambios degenerativos en columna vertebral. No se observa lesiones óseas destructivas. Incurvación escoliótica en columna dorsal en S itálica.

Impresión:
Enfisema pulmonar. Ateromatosis aortocoronaria. Tromboembolismo pulmonar de aspecto agudo segmentario y subsegmentario basal derecho, sin signos de sobrecarga ventricular derecha.